TC DE TÓRAX

HALLAZGOS:
Via aerea superior y bronquios principales permeables. Calibre conservado. Corazón de configuración normal. No se observa derrame pericardico. Catéter yugular izquierdo con extremo distal en la vena cava superior. No se visualizan adenopatias mediastinicas. No se observan focos de condensación, masas, ni nódulos sólidos no calcificados de carácter sospechoso. No se evidencia derrame pleural.

IMPRESIÓN:
Examen sin hallazgos patológicos.